DESCRIPCIÓN DE HALLAZGOS: Vía aérea principal permeable. No se observa focos de condensación. Imagen quística aislada de 4 mm en el segmento basal posterior del lóbulo inferior derecho. Dos nódulos sólidos de 7 y 5 mm en el segmento basal posterior del lóbulo inferior derecho. Nódulo de 3 mm en segmento anterior del lóbulo superior izquierdo. No se observa derrame pleural. Grandes vasos del mediastino de calibre y trayecto conservados. Corazón de tamaño normal. Linfonodos mediastínicos de tamaño normal. Reservorio en pared torácica anterior derecha con catéter con extremo en aurícula derecha.
IMPRESIÓN: Nódulos pulmonares bilaterales de naturaleza indeterminada.